Tomografía computada de tórax

Hallazgos:
Árbol traqueo-bronquial principal permeable. Atelectasias subsegmentarias en el LM y língula, atelectasia parcial de ambos lóbulos inferiores, asociado a derrame pleural de leve cuantía, mayor a izquierda No se observa imágenes de condensación. Nódulo subsólido de 3,5 mm en el LM (imagen 170). No se identifican nódulos sospechosos mayores de 4 mm. Moderado a severo derrame pericárdico de baja densidad. Corazón aumentado de tamaño , principalmente a expensas de la aurícula y ventrículo derecho. Calcificaciones de arterias coronarias. Grandes vasos mediastínicos permeables. Dilatación de la aorta ascendente de hasta 43 mm, normalizando su calibre en los restantes segmentos evaluables. Ateromatosis cálcica aortica. Dilatación del tronco de la arteria pulmonar de hasta 37 mm. Se observan defectos de llene en ramas para el segmento basal anteromedial del lóbulo inferior izquierdo y dudoso defecto de llene de rama del segmento basal lateral del lóbulo inferior derecho. No se observan linfonodos mediastínicos aumentados de tamaño. Esqueleto torácico sin lesiones infiltrativas evidentes.

Impresión:
Hallazgos compatibles con tromboembolismo pulmonar bilateral con posible sobrecarga de cámara derecha. Moderado a severo derrame pericárdico. Cardiomegalia. Derrame pleural bilateral de leve cuantía, mayor a izquierda. Atelectasias parciales bibasales y subsegmentarias en el LM y língula. Dilatación de la arteria pulmonar y aorta ascendente. Nodulo subsólido de naturaleza indeterminada. Ateromatosis cálcica de aorta, arterias coronarias.